Tomografía computada de tórax

Hallazgos:
Vía aérea principal permeable. No se observan focos de condensación ni nódulos mayores de 5mm, No se observa derrame pleural ni neumotórax. Grandes vasos mediastínicos de calibre conservado. Corazón de tamaño normal. Linfonodos mediastínicos de tamaño normal. Cambios de aspecto post quirúrgico en la pared anterior el tórax con fracturas de las uniones condrocostales a derecha. Lateralización del esternón a derecha y rotación en sentido horario. No se observan cambios significativos al comparar con estudio previo.

Impresión diagnóstica:
Control de Pectus carinatum operado. Examen sin hallazgos significativos.